TC DE TÓRAX

HALLAZGOS:
Árbol traqueo-bronquial principal permeable. Pulmones adecuadamente insuflados. Opacidades de predominio en áreas dependientes, asociado a vidrio del lado mal delimitado en lóbulos inferiores probablemente de origen hipoventilatorio. Finas bandas atelectásicas en los lóbulos inferiores y la língula. No se observan focos de condensación ni nódulos sospechosos. Superficies pleurales y pericardio sin alteraciones. Corazón de tamaño normal. Grandes vasos mediastínicos de trayecto y calibre normales. El tronco de la arteria pulmonar mide 26 mm. Mínima ateromatosis cálcica del arco aórtico. No se observan linfonodos mediastínicos aumentados de tamaño. No se observan lesiones óseas de aspecto agresivo. Imagen nodular hipodensa en el lóbulo tiroideo izquierdo.

IMPRESIÓN:
Opacidades pulmonares descritas en lóbulos inferiores, posiblemente de origen hipoventilatorio. Nódulo tiroideo izquierdo, se sugiere complementar con examen dirigido con ultrasonido.